Descripción de hallazgos: Arteria pulmonar permeable y de calibre normal sin evidencias de trombosis en relación a ramas segmentarias y subsegmentarias. En comparación a examen previo del 2008, persiste disminución de calibre de la arteria interlobar izquierda así como también agrupación de bronquios segmentarios del lóbulo inferior izquierdo con presencia de bronquiectasias saculares, lo que pudiera traducir bronquiolitis. Aorta permeable y de calibre normal con placas ateromatosas blandas y calcificadas. Corazón de tamaño normal sin derrame pericardico. Adenopatías en ventana aorto pulmonar de hasta 10 mm sin cambios respecto a examen previo. Campos pulmonares sin imágenes de condensación, con atelectasias subsegmentarias en lingula y lóbulo medio. No se observan nódulos. No hay derrame pleural.
Impresión: Examen negativo para TEP